Tomografía computada de tórax
Descripción de hallazgos: Examen técnicamente adecuado, con buena opacificación de la arteria pulmonar y sus ramas. No se observan defectos de llene en el árbol arterial pulmonar compatibles con trombos. Tronco de la arteria pulmonar de calibre aumentado, mide 42 mm de diámetro. Cámaras cardiacas de tamaño conservado, con relación VD/VI < 1. Grandes vasos mediastínicos sin alteraciones. Como variante anatómica se identifica el origen de la arteria carótida común izquierda desde el tronco braquiocefálico. Placas de ateroma parcialmente calcificada del arco aórtico, arterias coronarias, vasos supraaórticos y aorta descendente. No se observan linfonodos mediastínicos aumentados de tamaño. Mínimo derrame pleural derecho, leve derrame pleural izquierdo. Pericardio sin alteraciones. Árbol traqueo-bronquial principal permeable. Extensa enfermedad intersticial difusa con un bronquiectasias y bronquiolectasias por tracción, opacidades reticulares con compromiso subpleural difusas, con panalización de predominio en ambas bases, mayores a derecha. Presenta también opacidades en vidrio esmerilado de predominio en el hemicampo derecho. Atelectasias segmentarias basales del lóbulo inferior izquierdo. Múltiples lesiones osteoblásticas con compromiso de todos de los cuerpos vertebrales dorsales, cervicales y lumbares evaluados, parrilla costal y esternón. Hemangioma en el octavo cuerpo vertebral. En la región mamaria se identifica derecha se identifica masa de 60 x 23 X 37 mm en sus diámetros transverso, anteroposterior y longitudinal respectivamente, con algunas calcificaciones en su espesor. Signos de daño hepático crónico caracterizados por hígado de contornos nodulares, disminución de tamaño del lóbulo hepático derecho y aumento relativo del tamaño del lóbulo caudado. Líquido peritoneal.
Impresión: Examen sin evidencias de tromboembolismo pulmonar. Enfermedad pulmonar intersticial difusa con elementos de fibrosis. Aumento del calibre de la arteria pulmonar lo que representa signos de hipertensión pulmonar. Atelectasias segmentarias basales izquierdas. Mínimo derrame pleural derecho, leve derrame pleural izquierdo. Masa mamaria derecha de aspecto neoplásico. Múltiples lesiones osteoblásticas entrada del esqueleto óseo evaluado, de aspecto secundario. Signos de Daño hepático crónico. Ascitis.